TC DE TÓRAX
ANTECEDENTES CLÍNICOS: Aspergilosis pulmonar. Control. Se compara con tomografía del 29 de mayo.
DESCRIPCIÓN DE HALLAZGOS: La mayoría de las lesiones nodulares pequeñas ha resuelto la imagen de cavitación y en las lesiones de mayor tamaño ha disminuido la excavación. La condensación excavada del segmento anterior del lóbulo superior derecho ha disminuido la excavación y ha aumentado el componente líquido y de condensación. Persiste una extensa condensación con disminución de volumen en el lóbulo inferior derecho, sin cambios. No se han agregado otros focos de condensación o nódulos. No se observa derrame pleural. Corazón y grandes vasos sin cambios. No hay signos tromboembolismo pulmonar. No se observan adenopatías mediastínicas o hiliares. Estructura ósea sin lesiones.